TC DE TÓRAX
DESCRIPCIÓN DE HALLAZGOS: Vía aérea central principal permeable. No se identifican imágenes de condensación. Bandas atelectásicas bibasales No se observan nódulos pulmonares sospechosos mayores de 3 mm. Grandes vasos mediastínicos de calibre y trayecto normales. Superficies pleurales y pericardio sin alteraciones. No se identifican adenopatías mediastínicas, hiliares ni axilares. Esqueleto torácico sin lesiones infiltrativas evidentes. Pequeña imagen esclerótica en sexto arco costal anterior derecho, de aspecto no agresivo.
IMPRESIÓN: Examen torácico sin evidencia de diseminación.